Informe de TC de tórax
Descripción de hallazgos: Árbol traqueo-bronquial permeable. Pulmones adecuadamente insuflados. No se observa condensaciones. Nódulo solido espiculado en el segmento ápico-posterior del lóbulo superior izquierdo que mide 13 mm asociado a pequeños nódulos satélites (imagen 73), contacta la pleura mediastínica a nivel del arco aórtico, y en su interior se observa un bronquio dilatado. Nódulo en vidrio esmerilado de 9 mm en el segmento antero-medial del lóbulo inferior izquierdo (imagen 237), sin cambios significativos respecto a tomografía de abdomen precedente. Línea parenquimatosa, con contorno nodular de aproximadamente 5 mm (imagen 163) Superficies pleurales y pericardio sin alteraciones. Corazón de tamaño normal. Grandes vasos mediastínicos de trayecto y calibre normales. No se observan linfonodos mediastínicos mayores de 10 mm. Esqueleto torácico sin lesiones traumáticas ni infiltrativas evidentes. Leve espondilosis dorsal.
Impresión: Nódulo del lóbulo superior izquierdo diagnóstico diferencial entre una lesión de tipo inflamatoria (particularmente infección granulomatosa) versus neoplásica. Nódulo subsólido del lóbulo inferior izquierdo , indeterminado.